Descripción de hallazgos:
Árbol tráqueo bronquial principal permeable. Atelectasias subsegmentaria basales izquierdas y lingulares. No se observan focos de condensación. Tenue patrón en mosaico bilateral y algunas opacidades en vidrio esmerilado de predominio en lóbulos superiores, inespecíficos. Nódulo sólido de 5 mm en el segmento basal lateral del lóbulo inferior izquierdo. Superficies pleurales y pericardio sin alteraciones. Corazón de tamaño conservado. Vasos mediastínicod de calibre y trayectos conservados. La arteria pulmonar mide 26 mm. Nódulo hipodenso tiroideo izquierdo de 11 mm. No se observa linfonodos mediastínicos aumentados de tamaño. Hernia hiatal por deslizamiento, con contenido de fondo gástrico y abundante tejido adiposo en el tórax. No se observan lesiones traumáticas ni sustitutivas del esqueleto torácico. Nódulo hipodenso de 14 mm en el riñón derecho de naturaleza indeterminada. Contenido hiperdenso vesicular y posible divertículo duodenal de la 3ra porción.

Impresión diagnóstica:
Nódulo sólido de 5 mm en el lóbulo inferior izquierdo, de aspecto indeterminado. Hernia hiatal por deslizamiento. Nódulo tiroideo izquierdo.